Informe de TC de tórax
Descripción de hallazgos: Vía aérea principal permeable. Pequeño traqueocele posterolateral derecho. No se observa focos de condensación ni derrame pleural. Banda atelectásica lingular. Grandes vasos mediastínicos permeables y de calibre conservado. Corazón de tamaño normal. No se observa derrame pericárdico. Linfonodos mediastínicos e hiliares de tamaño normal. Pequeños nódulos hipodensos tiroideos bilaterales. Sin lesiones óseas de carácter agresivo. Ascenso diafragmático izquierdo.
Impresión: Pequeños nódulos tiroideos.